TC de tórax

Hallazgos:
Árbol traqueo-bronquial principal permeable. Pulmones adecuadamente insuflados, sin imágenes de nódulos. Opacidades en vidrio esmerilado confluentes peribroncovasculares en el segmento superior del lóbulo inferior izquierdo y en menor medida, en el segmento basal posterior. Superficies pleurales y pericardio sin alteraciones. Corazón de tamaño normal. Grandes vasos mediastínicos de trayecto y calibre normal. No se observa linfonodos mediastínicos aumentados de tamaño. No se observa lesiones óseas traumáticas ni destructivas en el esqueleto torácico. Leves cambios degenerativos a nivel dorsal. Aumento de tamaño difuso de la glándula tiroides.

Impresión:
Opacidades en vidrio esmerilado en el LII, que puede corresponder a proceso inflamatorio-infeccioso. Sin evidencias de diseminación secundaria. Bocio difuso leve.